Informe de TC de tórax
Hallazgos: Tráquea y bronquios principales permeables. No se observan focos de condensación en el parénquima pulmonar. Múltiples quistes bilaterales de hasta 20 mm. de diámetro. Atelectasia parcial del lóbulo inferior izquierdo, asociado a banda lineal gruesa e hiperinsuflación relativa del segmento anteromedial, de aspecto secuelar. Finas opacidades lineales de aspecto cicatricial en el lóbulo inferior derecho Pequeños nódulos calcificados. Corazón de tamaño normal. No se observa derrame pericárdico. No se identifica linfonodos mediastínicos mayores de 10 mm de diámetro ni derrame pleural. Grandes vasos mediastínicos de calibre normal, con algunas placas de ateroma calcificadas en la aorta y en las arterias coronarias
Impresión diagnóstica: Quistes pulmonares bilaterales que podrían estar en el contexto de neumonia intersticial linfocítica. Pequeños nódulos pulmonares de aspecto benigno. Ateromatosis cálcica de la aorta.